Informe de TC de tórax
Antecedentes clínicos de Ca gástrico en etapificación. Hallazgos. Tráquea y bronquios de calibre normal, permeables. Engrosamiento bronquial bilateral. Enfisema pulmonar paraseptal y centrolobulillar en ambos lóbulos superiores. Discreto retículo fino subpleural en áreas de enfisema . No se identifican áreas de condensación ni lesiones nodulares pulmonares. Nódulo en la cisura menor derecha de 5 mm (imagen 168) con características de linfonodo típico. No hay evidencia derrame pleural. Corazón de tamaño y configuración normales. Arteria pulmonar de calibre normal. Aorta de calibre y trayecto normales, con placas de ateroma calcificadas en cayado. Tronco vasculares supraaórticos calibres normales, con leve ateromatosis cálcica en tronco braquiocefálico. No se identifican adenopatías en mediastino. No hay evidencias de lesiones óseas. Cambios degenerativos dorsolumbares. Quiste cortical simple en riñón izquierdo.
Impresión: Examen sin evidencias de diseminación al tórax. Moderado enfisema pulmonar, asociado a bronquiolitis respiratoria con fibrosis, entidades vinculadas a hábito tabáquico. Leve ateromatosis aórtica y de troncos vasculares supraaórticos.